TOMOGRAFÍA COMPUTADA DE TÓRAX
DESCRIPCIÓN DE HALLAZGOS: Tronco de la arteria pulmonar de calibre normal. Aorta torácica permeable y de calibre conservado, sin imágenes parietales espontáneamente densas ni flap de disección. Venas principales del mediastino de calibre conservado y permeables. Corazón de tamaño normal, con algunas calcificaciones en arterias coronarias. Pequeña hernia hiatal por deslizamiento. Linfonodos cervicales inferiores bilaterales levemente aumentados de tamaño hasta 10 mm. Linfonodos retrocrurales bilaterales de hasta 6 mm. Vía aérea principal permeable. No se observa imágenes de condensación. Nódulo pulmonar de 4 mm derecho subpleural, posiblemente corresponde a linfonodo intrapulmonar. No se observa derrame pleural ni neumotórax.
IMPRESIÓN DIAGNÓSTICA: Linfonodos cervicales inferiores y retrocrurales levemente aumentados de tamaño. Ateromatosis cálcica de arterias coronarias. Pequeña hernia hiatal por deslizamiento.